Tomografía computada de tórax

Hallazgos:
Vía aérea principal permeable, secreciones en el lumen de la tráquea y engrosamiento difuso de las paredes bronquiales. No se observa focos de condensación. Tenues densidades en vidrio esmerilado perihiliares asociadas a leve engrosamiento septal liso bilateral. Bandas atelectásicas en lóbulos inferiores. Derrame pleural laminar bilateral. Grandes vasos mediastínicos de calibre normal. Calcificaciones en los velos de la válvula aórtica y algunas calcificaciones en la aorta ascendente tubular, arco y aorta descendente. Score de calcio de la válvula aórtica de 242,2 UA. Corazón con calcificaciones en el anillo mitral y dilatación de la aurícula izquierda. Calcificaciones coronarias. No se observa derrame pericárdico. No se identificaron adenopatías ni lesiones óseas. Densa calcificación mamaria derecha.

Impresión:
Algunos signos de edema pulmonar. Ateromatosis aortocoronaria. Leve dilatación de aurícula izquierda. Derrame pleural laminar bilateral.